HALLAZGOS: Examen limitado por artefacto de movimiento, lo que condiciona la interpretación de las imágenes. En estas circunstancias se aprecia que existe opacificación suficiente de la arteria pulmonar y hasta origen de sus ramas segmentarias. No se observan defectos de llene en el árbol arterial pulmonar principal y ramas segmentarias compatibles con trombos. Tronco de la arteria pulmonar de 26 mm de diámetro. Cámaras cardiacas de tamaño conservado, con relación VD/VI < 1. Aorta contrastada hasta la porción proximal de la aorta descendente, de forma elongada y con numerosas calcificaciones parietales. No se logra identificar flap de disección. Vasos supraaórticos con calcificaciones parietales y tortuosos. Calcificaciones parietales de arterias coronarias. No se observan linfonodos mediastínicos aumentados de tamaño. Superficies pleurales y pericardio sin alteraciones. Árbol traqueo-bronquial principal permeable. Pulmones hipoinsuflados, sin imágenes de condensación ni nódulos mayores de 4 mm. Atelectasias subsegmentarias bibasales y de los segmentos anteriores de los lóbulos superiores. Osteopenia del esqueleto torácico. Fracturas compresivas de los cuerpos vertebrales de D6, D7, D12, L1 y en menor medida D8, de temporalidades indeterminadas. Fractura de aspecto antiguo de los arcos costales laterales izquierdos 2°, 3° y 6° y a derecha de los arcos costales posteriores 5°, 10° ,11° y 12° y arco lateral de costilla 6. Prominente nódulo tiroideo del lóbulo izquierdo con realce heterogéneo al estudio con contraste que mide aproximadamente 44 x 42 mm de diámetro que se extiende hacia el mediastino superior.
IMPRESIÓN: Atelectasias subsegmentarias bilaterales. Extensa ateromatosis aórtica calcificada, de vasos supraaórticos y de arterias coronarias. Fracturas compresivas de los cuerpos vertebrales de D6, D7, D12, L1 y en menor medida D8, de temporalidades indeterminadas y fracturas de arcos costales bilaterales. Prominente nódulo tiroideo izquierdo de naturaleza indeterminada, se sugiere estudio dirigido con ecografía cervical.